Informe de TC de tórax
Descripción de hallazgos: Árbol traqueo bronquial principal permeable. Estructuras vasculares mediastínicas sin alteraciones. Linfonodos mediastínicos paratraqueales superiores e inferiores no mayores de 5- 6 mm de diámetro en el eje menor. Foco de condensación en segmentos basales del lóbulo inferior izquierdo. Se asocia a derrame pleural derecho de leve a moderada cuantía. La distribución del derrame sugiere algún grado de loculación apreciándose un bolsillo paracardìaco. La pleura presenta un realce con el medio de contraste y engrosamiento micronodular. A derecha también se observa algunas zonas de aumento de grosor de la pleural micronodular. No se observa derrame pleural a derecha. Cámaras cardíacas de tamaño normal.